Hallazgos:
Tráquea y bronquios permeables. Tenue patrón en vidrio esmerilado periférico bilateral asociado a imágenes quísticas que es difícil precisar si corresponden sólo a fibrosis o enfisema asociado. No se observan focos de condensación ni nódulos. Superficies pleurales normales, sin derrame. Grandes vasos mediastínicos de trayecto y calibre conservado. Corazón de tamaño normal. Pericardio sin alteraciones. Linfonodos hiliares y mediastínicos de tamaño normal. No se observan lesiones óseas destructivas.

Impresión:
Signos de enfermedad pulmonar intersticial secundaria a colagenopatía.